TC de tórax
Descripción de hallazgos: Árbol tráqueo-bronquial principal permeable. Leve neumotorax derecho con tubo de drenaje ipsilateral con extremo distal contactando aurícula derecha y esófago. Condensaciónes atelectásica bibasales mayores a derecha. No se observan nódulos sospechosos. Leve derrame pleural a derecha y laminar a izquierda. No se observa linfonodos mediastínicos aumentados de tamaño. Grandes vasos mediastínicos de trayecto y calibre normal. Corazón de tamaño en limite normal alto.
Impresión diagnóstica: Leve neumotórax derecho con tubo de drenaje pleural en estrecho contacto con mediastino. Condensaciones atelectásica bibasales mayores a derecha. Leve derrame pleural derecho y laminar izquierdo.